INFORME DE TC DE TÓRAX

DESCRIPCIÓN DE HALLAZGOS:
Árbol tráqueo-bronquial principal permeable. Grandes vasos mediastínicos de trayecto y calibre normal. Pulmones bien insuflados, no se observan focos de condensación ni nódulos. No se observa derrame pleural. Linfonodos mediastínicos de tamaño normal. Corazón de tamaño normal.

IMPRESIÓN:
Examen sin hallazgos de significado patológico.